Descripción de hallazgos:
Árbol traqueo-bronquial principal permeable. Pulmones sin imágenes de condensación. Pequeños nódulos pulmonares calcificados en el lóbulo medio (imagen 116), en lóbulo inferior derecho (imagen 170) y en el lóbulo inferior derecho (imagen 197). Atelectasias subsegmentarias en lóbulo inferior izquierdo, lóbulo medio y língula. Mínimo enfisema paraseptal. Superficies pleurales y pericardio sin alteraciones. Corazón de tamaño normal. Grandes vasos mediastínicos de trayecto y calibre normales. No se observa linfonodos mediastínicos aumentados de tamaño. Múltiples fracturas costales de arcos anteriores y posteriores a derecha, con signos de consolidación en evolución, algunas de ellas asociadas a discreta masa de partes blandas que sugiere localización secundaria. Espondilosis dorsal. Pequeño defecto diafragmático posterior derecho.

Impresión:
Atelectasias subsegmentarias en lóbulo inferior izquierdo, lóbulo medio y língula. Mínimo enfisema pulmonar. Fracturas costales de arcos anteriores y posteriores derechos, algunas con imágenes de partes blandas, que sugieren su localización secundaria.